Tomografía computada de tórax

Hallazgos:
Tráquea y bronquios principales permeables. En el segmento anterior del lóbulo superior derecho se observa un nódulo no calcificado de 4 mm que no presenta variaciones al comparar con estudio previo. No han aparecido otros nódulos. No se observan focos de condensación ni signos de enfermedad intersticial. Engrosamiento focal pleural en la base derecha sin variación. Grandes vasos de configuración y calibre normal. Ateromatosis aórtica. No se observan linfonodos hiliares o mediastínicos aumentados de tamaño, sólo un linfonodo prominente paraaórtico izquierdo, de 8 mm, también sin variación.

Impresión:
Control Ca de colon. Nódulo pulmonar derecho sin cambios.